Informe de TC de tórax

Hallazgos:
Se obtiene adecuada opacificación de arteria pulmonar. El tronco de la arteria pulmonar se observa de calibre normal (22mm) Defecto de llene en arteria subsegmentaria del segmento basal posterior del lobulo inferior derecho. Corazón de tamaño normal. Relación ventrículo izquierdo-ventrículo derecho es igual a 1. Árbol tráqueo-bronquial principal permeable. Grandes vasos mediastínicos de trayecto y calibre normal. Pulmones bien insuflados, sin sombras de condensación ni nódulos. Bandas atelectasicas basales izquierdas. No se observa derrame pleural. No se observa linfonodos mediastínicos aumentados de tamaño.

Impresión:
Hallazgos compatibles con tromboembolismo pulmonar de arteria subsegmentaria del segmento basal posterior del LID.